Informe de TC de tórax
Hallazgos: Hemidiafragma izquierdo ascendido con cambios quirúrgicos en el pulmón izquierdo, sin variación. Árbol traqueo-bronquial principal permeable. Pulmones hipoinsuflados. No se observan imágenes de condensación ni nódulos sospechosos mayores a 5 mm. Atelectasias pasivas de lóbulos inferiores y atelectasias subsegmentarias del lóbulo medio. Retracción pleural y algunas bronquiectasias por tracción apicales posteriores izquierdas de aspecto secuelar, sin cambios. Leve derrame pleural bilateral, mayor a derecha. No se observa derrame pericárdico. Tronco de la arteria pulmonar de 31 mm de diámetro. Corazón de tamaño aumentado. Calcificación del plano valvular mitral. Ateromatosis coronaria. Grandes vasos mediastínicos de calibre conservado, aorta levemente elongada con ateromatosis cálcica. No se observan linfonodos mediastínicos e hiliares mayores a 10 mm. Leve espondilosis dorsal. No se observan lesiones óseas traumáticas ni destructivas . Tiroides aumentada de tamaño, con realce heterogéneo, su lóbulo izquierdo se encuentra parcialmente intratorácico con algunos nódulos hipodensos de hasta 16 mm.
Impresión: Aumento de tamaño de cavidades cardiacas Derrame pleural laminar bilateral. Leve dilatación del tronco de la arteria pulmonar. Ateromatosis aortocoronaria. Calcificación del plano valvular mitral. Bocio multinodular. Evaluar dirigidamente con ecografía.